Antecedentes clínicos: Estenosis subclavia izquierda. Cirugía de revascularización miocárdica.
Descripción de hallazgos: Aorta torácica de trayecto y calibre conservado. Placas de ateroma en la pared aórtica. Placa de ateroma obstructiva en el origen de la arteria subclavia izquierda con estenosis mayor del 70%, previo a la emergencia de la arteria vertebral. Tronco braquiocefálico derecho y AC izquierda de trayecto y calibre conservado, sin evidencia de estenosis. Vía venosa con extremo en vena cava superior. Cambios quirúrgicos en el mediastino. No se observan colecciones o signos inflamatorios. Corazón de tamaño normal. Linfonodos hiliares o mediastínicos de tamaño normal. Tráquea y bronquios permeables. Leve derrame pleural bilateral y atelectasia pasiva de lóbulos inferiores. No se observan focos de condensación ni nódulos sospechosos. Banda atelectásicas subsegmentarias basales. Suturas metálicas esternales. No hay signos de dehiscencia.
Impresión diagnóstica: Cambios quirúrgicos de revascularización miocárdica. Leve derrame pleural bilateral y atelectasia pasiva de lóbulos inferiores. Aterosclerosis aórtica. Estenosis severa de arteria subclavia izquierda.